Tomografía computada de tórax
Descripción de hallazgos: Adecuado contraste de la arteria pulmonar y sus ramas principales. Defecto de llene hipodenso central lineal en la arteria lobar inferior derecha, compatible con trombo. Tronco arterial pulmonar de calibre normal. Corazón de tamaño aumentado, por crecimiento del VI. Calcificaciones coronarias. No se observa derrame pericárdico. Stent en arteria circunfleja. No se observa derrame pleural. Superficie pleural lisa. Vía aérea principal permeable. No se observa focos de condensación ni nódulos pulmonares sospechosos. Bandas atelectásicas basales derechas. No se observan lesiones óseas infiltrativas. Calcificación de 4 mm en el seno renal derecho.
Impresión: Tromboembolismo pulmonar del lóbulo inferior derecho, de aspecto no reciente, sin signos de sobrecarga ventricular derecha. Ateromatosis coronaria. Dilatación ventricular izquierda. Nefrolitiasis derecha no obstructiva.